TC DE TÓRAX

HALLAZGOS:
Vía aérea principal permeable. Bronquio traqueal para el segmento apical del lóbulo superior derecho. No se observa focos de condensación. Nódulo de 3 mm en segmento basal lateral del lóbulo inferior izquierdo (imagen 96). No se observa nódulos pulmonares sospechosos. No se observa derrame pleural. Grandes vasos mediastínicos de calibre conservado. Corazón de tamaño normal. Linfonodos mediastínicos de tamaño normal. No se observa adenopatías hiliares ni axilares. Esqueleto torácico sin lesiones destructivas.

IMPRESIÓN:
Pequeño nódulo pulmonar del lóbulo inferior izquierdo, de aspecto no agresivo. Bronquio traqueal derecho.